TOMOGRAFÍA COMPUTADA DE TÓRAX

HALLAZGOS:
Árbol traqueo-bronquial principal permeable. Persisten algunas imágenes de engrosamiento bronquial bilateral, asociado a numerosas pequeñas opacidades nodulares centrolobulillares, algunas con patrón tipo árbol en brote; que al comparar con estudio previo muestran disminución en número, densidad y extensión, particularmente con respecto al compromiso de los segmentos posteriores del lóbulo superior derecha, lóbulo medio, língula y segmentos superiores de ambos lóbulos inferiores. También se aprecia menor compromiso hacia las bases pulmonares. No se han agregado focos de condensación ni relleno alveolar significativos. No se identifica derrame pleural ni pericárdico. Corazón de tamaño normal. Grandes vasos mediastínicos de trayecto y calibre normales. Adenopatías paratraqueales superiores derechas de hasta 14 mm, que han aumentado levemente de tamaño (en el examen previo 11 mm). Se han agregado algunas adenopatías hiliares bilaterales, que en este control miden entre 10 y 13 mm (estudio previo hasta 10 mm). Dudoso engrosamiento regular y segmentario del esófago torácico en su tercio proximal. ¿Inflamatorio? Esqueleto torácico sin lesiones agresivas evidente.

IMPRESIÓN DIAGNÓSTICA:
Disminución de las numerosas opacidades nodulares centrolobulillares respecto a estudio previo, hallazgo que puede corresponder a bronquiolitis infecciosa en resolución. Adenopatías mediastínicas e hiliares bilaterales, indeterminadas, Dudoso engrosamiento del esófago torácico de su tercio proximal, considerar evaluar en forma dirigida de estimarse necesario.